Informe de TC de tórax
Hallazgos: No se observa condensaciones. Imágenes aisladas de enfisema centrolobulillar bilateral, sin cambios. Ha aparecido derrame pleural izquierdo de leve cuantía. Derrame pleural laminar derecho. Los pequeños nódulos paracisural menor derecho de 2 mm (imagen 193), subpleural del segmento lateral del lóbulo medio (imagen 238), de 3 mm y el nódulo de 3 mm en el segmento basal lateral LID (imagen 236) no muestran cambios significativos de tamaño. Persiste nódulo en vidrio esmerilado de 6 mm en el segmento lateral del lóbulo medio (imagen 241), sin cambios de tamaño. Corazón de tamaño normal. Grandes vasos mediastínicos de trayecto y calibre normales. No se observa linfonodos mediastínicos mayores de 10 mm. Ha aparecido una adenopatía hiliar derecha mide 12 mm. Esqueleto torácico sin lesiones destructivas evidentes. Reservorio pectoral izquierdo con catéter con extremo distal proyectado en aurícula derecha.
Impresión: Estabilidad de tamaño de los nódulos pulmonares bilaterales. Ha aparecido leve derrame pleural izquierdo, derrame laminar derecho y una adenopatía hiliar derecha. Resto sin cambios.